Hallazgos:
Examen con artefacto de movimiento respiratorio. Engrosamiento difuso de las paredes bronquiales. Diminución de calibre en ambos bronquio fuentes, disminuyendo progresivamente su calibre hacia los bronquios segmentarios con algunas imágenes de taponamiento mucoso. Enfisema paraseptal y centrolobulillar. Múltiples focos de relleno alveolar de distribución periférica, comprometiendo el lóbulo superior izquierdo de mayor cuantía hacia su segmento apicoposterior y anterior, asociado a múltiples nódulos en morfología en "árbol en brote" regionales y engrosamiento de paredes bronquiales adyacentes. Foco de condensación en el segmento apical de lóbulo superior derecho. Derrame pleural izquierdo con densidad líquida. Pequeño lóculo de derrame en la cisura. Atelectasias pasivas en segmentos basales de lóbulo inferior izquierdo. Corazón de tamaño normal. Escaso derrame pericárdico. Grandes vasos mediastínicos de trayecto y calibre conservados. Marcada ateromatosis del cayado aórtico y vasos supraaórticos y valvulares. Adenopatías cervicales y mediastínicas de hasta 12 mm de ubicación prevascular. Esqueleto torácico sin evidencia de lesión traumática ni destructiva. Clips quirúrgicos en lecho vesicular. Múltiples lesiones de aspecto quísticas renales mayor a derecha.

Impresión:
Foco de condensación del lóbulo superior izquierdo, con nódulos de morfología en "árbol en brote" asociado a engrosamientos de las paredes bronquiales, sugerente de proceso inflamatorio - infeccioso. Pequeño foco de relleno alveolar derecho. Derrame pleural izquierdo loculado de gran cuantía asociada a atelectasia casi completa del lóbulo inferior izquierdo. Derrame posiblemente loculado cisural. Adenopatías cervicales y mediastínicas. Derrame pericárdico de leve cuantía. Ateromatosis del cayado aórtico y vasos supra aórtico. Leve enfisema pulmonar. Quiste renales bilaterales.